TC DE TÓRAX
DESCRIPCIÓN DE HALLAZGOS: Examen técnicamente adecuado, con buena opacificación de la arteria pulmonar y sus ramas. No se observan defectos de llene en el árbol arterial pulmonar que sugieran trombos. Tronco de la arteria pulmonar de 26 mm de diámetro. Cámaras cardiacas de tamaño conservado, con relación VD/VI < 1. Grandes vasos mediastínicos sin alteraciones. Placas ateroma calcificadas en la aorta y arterias coronarias. No se observa linfonodos mediastínicos aumentados de tamaño. Linfonodos hiliares pulmonares bilaterales de hasta 10 mm. Derrame pleural bilateral, de leve cuantía a derecha y de moderada cuantía a izquierda sin signos evidentes de organización. Pericardio sin alteraciones. Árbol traqueo-bronquial principal permeable. Pulmones sin imágenes de condensación. Opacidades nodulares centrolobulillares mal definidas e imágenes en vidrio esmerilado peribroncovasculares periféricas de predominio en el lóbulo superior derecho y ambos lóbulos inferiores, asociadas a leve engrosamiento septal liso de predominio bibasal. Atelectasia parcial de segmentos basales posteriores izquierdos. Leve enfisema paraseptal. Esqueleto torácico sin lesiones destructivas ni traumáticas evidentes. Densidad en el lumen de la vesícula biliar, parcialmente caracterizable.
IMPRESIÓN: Examen sin evidencias de tromboembolismo pulmonar. Opacidades en vidrio esmerilado pulmonares bilaterales, que puede tener un origen inflamatorio - Infeccioso dentro de otras posibilidades. Derrame pleural bilateral, de moderada cuantía a izquierda y leve a derecha. Atelectasia parcial del lóbulo inferior izquierdo. Leve enfisema pulmonar. Ateromatosis aortocoronaria. Densidad en el lumen de la vesícula biliar, parcialmente caracterizable, puede corresponder a litiasis.